Informe de TC de tórax
Hallazgos: Artefacto de movimiento. Vía aérea principal permeable. Tubo endotraqueal a 2 cm de la carina. Pulmones hipoinsuflados. Foco de condensación y atelectasis en el lóbulo inferior derecho y atectasia parcial del lóbulo inferior izquierdo, sin cambios significativos respecto a examen previo. Leve derrame pleural bilateral. No se observa neumotórax. Grandes vasos mediastínicos de trayecto conservado. El tronco de la arteria pulmonar mide 32 mm. Placas de ateromas calcificadas parietales aórticas. Corazón aumentado de tamaño, con crecimiento de la aurícula izquierda. Calcificaciones en arterias coronarias. No se observa linfonodos mediastínicos aumentados de tamaño. Bocio multinodular con componente endotorácico, principalmente del lóbulo izquierdo. Catéter venoso yugular derecho con extremo en tronco venoso braquiocefalico derecho. Sonda enteral con extremo distal infradiafragmático.
Impresión diagnóstica: Focos de condensación y atelectasia de los lóbulos inferiores sin variaciones significativas. Leve derrame pleural bilateral sin cambios. Auemtno de calibre de la arteria pulmonar. Cardiomegalia con crecimiento de aurícula izquierda. Ateromatosis cálcica aórtica y de arterias coronarias. Bocio multinodular endotorácico.